Informe de TC de tórax
Hallazgos: Árbol tráqueo-bronquial principal permeable. Finas bronquiectasias periféricas del LM. Grandes vasos mediastínicos de trayecto y calibre normal. Los nódulos pulmonares persisten de igual tamaño sin aparición de nuevos nódulos. Pulmones bien insuflados, sin sombras de condensación. Linfonodo de 5 mm en ubicación paraaórtica izquierda, sin variación. No se observa linfonodos mediastínicos aumentados de tamaño. Corazón de tamaño normal. No se observa derrame pleural. Múltiples adenopatías axilares bilaterales, bien delimitados y sin signos de abscedación, que no han variado significativamente.
Impresión diagnóstica: Pequeños nódulos pulmonares de aspecto tomográfico indeterminado, estables. Adenopatías axilares bilaterales, sin variaciones respecto a estudio previo.